Tomografía computada de tórax
Descripción de hallazgos: Vía aérea principal permeable. No se observan imágenes de condensación. Pequeño nódulo pulmonar de 2 mm en el segmento basal lateral del lóbulo inferior derecho, sin cambios respecto a estudio previos desde el año 2010. No se observa derrame pleural. Grandes vasos mediastínicos de calibre conservado, con placas de ateroma calcificadas parietales aórticas y en troncos supraaórticos. Corazón de tamaño normal. Extensas calcificaciones en arterias coronarias. Linfonodos mediastínicos de tamaño normal.
Impresión: Pequeño nódulo pulmonar derecho sin cambios de tamaño desde 2010. Ateromatosis cálcica aórtica, de troncos supraaórticos y de arterias coronarias.